TC de tórax
Descripción de hallazgos: Árbol traqueo-bronquial principal permeable. No se observa focos de condensación. Persisten sin cambios los nódulos de 2 mm en el segmento anterior del lóbulo superior derecho (115) y del segmento basal lateral del lóbulo inferior izquierdo (230). Pleura y pericardio sin alteraciones. Corazón de tamaño normal. Aorta, arterias pulmonares y vena cava superior de calibre habitual, permeables. En la vena cava inferior se observa extenso trombo tumoral que ocluye completamente el lumen y se insinúa en aurícula derecha, que no ha variado significativamente respecto a examen previo. Este se acompaña de dilatación de las venas del sistema ácigos - hemiácigos y de las venas mamarias derechas. No se observa linfonodos mediastínicos mayores a 10 mm. Esqueleto torácico sin lesiones destructivas.
Impresión: Pequeños nódulos pulmonares de aspecto indeterminado, sin cambios con respecto a examen previo. Trombosis tumoral de la vena cava inferior con extensión a aurícula derecha.